TC DE TÓRAX

HALLAZGOS:
Tráquea y bronquios permeables y de calibre normal. Parénquima pulmonar de estructura normal, sin nódulos. Superficies pleurales normales. Grandes vasos de configuración y calibre conservado. Corazón de tamaño normal. Linfonodos hiliares y mediastínicos sin alteraciones.

IMPRESIÓN DIAGNÓSTICA:
Examen sin hallazgos significativos.